INFORME DE TC DE TÓRAX
HALLAZGOS: Vía aérea principal permeable con algunas secreciones en el lumen de la traquea y bronquios fuentes. Ascenso del hemidiafragma derecho. Atelectasia parcial de los lóbulos inferiores, mayor a izquierda. Opacidades en vidrio esmerilado en los lóbulos superiores, algunas peribroncovasculares y otras periféricas. Derrame pleural laminar a derecha y leve a izquierda, con densidad de líquido. No se observa neumotórax. Grandes vasos mediastínicos de trayecto y calibre conservados. Corazón de tamaño normal. No se observa derrame pericárdico. Linfonodos mediastínicos menores de 10 mm. Sonda enteral avanzada a abdomen. Catéter yugular derecho con extremo en confluencia venosa yugulo subclavia y catéter central izquierdo con extremo en vena innominada. Esqueleto torácico sin lesiones destructivas. Secuelas de fractura en arcos costales anteriores derechos.
IMPRESIÓN DIAGNÓSTICA: Leve derrame pleural izquierdo laminar a derecha. Atelectasias bibasales. Opacidades en vidrio esmerilado en los lóbulos superiores, que pudieran ser de origen inflamatorio.